Informe de TC de tórax
Descripción de hallazgos: Catéter de quimioterapia subclavio izquierdo con su extremo distal en vena cava superior. Vía venosa central subclavia derecha con su extremo distal en vena cava superior. Tráquea y bronquios principales de calibre conservado y permeables. Aorta, tronco de arteria pulmonar y vasos supraaórticos de calibre conservado y permeables. Cavidades cardíacas sin alteraciones. No se observa derrame pericárdico. No se observan adenopatías mediastínicas. Múltiples nódulos pulmonares bilaterales, el mayor de ellos de 22 mm. en el segmento posterior del lóbulo superior Se comparan los nódulos de los siguientes segmentos: SEGMENTO ACTUAL (mm) 02/11/2011 (mm) Posterior del LSD 22 22 Superior del LID 8.8 8.9 Cisural derecho 8.9 9.3 Medial del LM 8.8 9.8 Lateral del LII 6.9 6.1 Anterior LSI 3.4 7.5 Atelectasias lineales basales bilaterales. Leve derrame pleural bibasal. No se observa neumotórax. Adenopatía axilar izquierda de 20 mm
Impresión diagnóstica: Sin evidencias de enfermedad infecciosa en el tórax. Metástasis pulmonares.